Informe de TC de tórax

Hallazgos:
Árbol traqueo-bronquial principal permeable. Tubo traqueal con extremo distal a 40 mm de la carina. Grandes vasos mediastínicos de calibre y trayecto normal. Sonda enteral en el trayecto esofágico. No se visualizan nódulos pulmonares sospechosos. Opacidades pulmonares bilaterales periféricas, de aspecto atelectásico. Corazón de tamaño normal No se observa derrame pleural ni pericárdico Adenopatías subcarinales de hasta 11 mm en el eje menor. No se identifican lesiones óseas torácicas traumática ni destructivas.

Impresión:
Atelectasias subsegmentarias bibasales. Aisladas adenopatías subcarinales.